TOMOGRAFÍA COMPUTADA DE TÓRAX
DESCRIPCIÓN DE HALLAZGOS: Aorta de calibre conservado en todos sus segmentos. No se observa flap de disección ni hematoma intramural. Vasos supraaórticos de trayecto y calibre conservados. Arterias bronquiales finas, sin evidencias de malformaciones vasculares. Tronco de la arteria pulmonar de 25 mm de diámetro. No se observa defectos de llenado en el árbol arterial pulmonar compatibles con trombos. Cámaras cardiacas de tamaño conservado, con relación VD/VI < 1. No se observa derrame pericárdico. Árbol traqueo-bronquial principal permeable, con algunas secreciones mucosa aisladas. Engrosamiento difuso las paredes bronquiales. No se observan focos de condensación ni nódulos sospechosos. No se identifican linfonodos mediastínicos aumentados de tamaño. No se aprecia derrame pleural. Esqueleto torácico sin evidencia de lesiones traumáticas ni destructivas.
IMPRESIÓN: Examen sin hallazgos patológicos.